TC de tórax

Descripción de hallazgos:
Vía aérea principal permeable. No se observa focos de condensación ni nódulos sospechosos. Pequeño nódulo calcificado izquierdo (imagen 138), benigno. Superficies pleurales sin alteraciones. Corazón de tamaño normal. Pericardio fino. Grandes vasos mediastínicos de trayecto y calibre normales. No se observan adenopatías mediastínicas. Tampoco hay evidencia de lesiones óseas de aspecto agresivo. Focos escleróticos aislados costales, sin cambios.

Impresión diagnóstica:
Sin evidencia diseminación torácica.